Informe de TC de tórax
Hallazgos: Árbol traqueo bronquial principal permeable. Presenta masa sólida ovalada de aspecto neoplásica ubicado en segmento posterior del lóbulo superior derecho con extensión hacia el lóbulo inferior en segmento superior, que mide unos 8 cm, es de estructura heterogénea con uso de contraste y se ve marginada por opacidad en vidrio esmerilado. La masa contacta ampliamente la pleura hacia posterior, sin evidente invasión de pared. Nódulo sólido de 8.6 mm ubicado en segmento lateral lóbulo medio, y otro nódulo sólido de 4 mm en lóbulo inferior izquierdo. Abundantes opacidades nodulares en vidrio esmerilado de distribución difusa bilateral. Parénquima pulmonar con enfisema centro-lobulillar leve de predominio en lóbulos superiores. No se observa derrame pericárdico. Grandes vasos mediastínicos son de calibre y trayecto conservado. Aorta ascendente mide 29 mm, aorta descendente 27 mm y tronco de arteria pulmonar 28 mm. Presenta ateromatosis aórtica. Corazón de tamaño normal. Linfonodo hiliar derecho aumentado de tamaño, mide 10.5 mm. ganglio en region aortopulmonar de 8 mm. El esqueleto axial muestra una discreta alteración difusa caracterizada por pequeñas áreas radiolucidas.
Impresión: Masa pulmonar del campo derecho consistente con neoplasia broncogenica. Nódulos pulmonares sólidos y adenopatías mediastinicas. Las opacidades en vidrio esmerilado podrían representar compromiso difuso de tipo bronquiolitis respiratoria. La alteración ósea difusa descrita es inespecifica.